TOMOGRAFÍA COMPUTADA DE TÓRAX
DESCRIPCIÓN DE HALLAZGOS: Árbol tráqueo-bronquial principal permeable. Engrosamiento bronquial difuso. Densidades reticulares intralobulillares de distribución predominante periférica hacia las bases, asociado a vidrio esmerilado y bronquiolectasias por tracción y bronquiectasias en lóbulos inferiores, sin cambios significativos respecto a controles previos. No se observa panalización. Persisten los nódulos sólidos en el segmento superior del LII de 5 mm (imagen 106), nódulo paracisural derecho (imagen 156) y nódulo de 12 mm en el segmento superior del LID (imagen 180). No han aparecido otros nódulos pulmonares mayores de 5 mm. Leve enfisema paraseptal y centroacinar. El tronco de la arteria pulmonar mide 32 mm. Ateromatosis calcificada en arco aórtico y aorta descendente. Pericardio sin alteraciones. No se observa derrame pleural. Corazón de tamaño normal. Adenopatías mediastínicas subaórticas y paratraqueal inferior derecha de hasta 10 mm. Dilatación del esófago distal. Dos pequeñas lesiones hepáticas hipodensas de hasta 12 mm, con densidad cercana al agua, que pueden corresponder a quistes.
IMPRESIÓN: Enfermedad pulmonar intersticial difusa con elementos de fibrosis, con patrón de posible UIP (UIP versus NSIP), sin cambios significativos. Dilatación del tronco de la arteria pulmonar. Nódulos pulmonares bilaterales de naturaleza indeterminada, sin cambios significativos de tamaño